INFORME DE TC DE TÓRAX

HALLAZGOS:
Al comparar con examen anterior ha aumentado la condensación del lóbulo superior derecho y segmento superior del lóbulo inferior del mismo lado. Existe una pequeña condensación en el lóbulo inferior derecho, en la región basal posterior del lóbulo inferior derecho sin cambios. Superficies pleurales normales. Grandes vasos de trayecto y calibre conservado. Vía venosa con extremo en vena cava superior. No se observa linfonodos mediastínicos aumentados de tamaño.

IMPRESIÓN:
Aumento de las imágenes de condensación al comparar con estudio anterior.